Descripción de hallazgos:
Examen técnicamente limitado por escaso contraste en arteria pulmonar. bajo esta condición, se ve la arteria pulmonar y sus ramas lobares permeables, de calibre y trayecto conservados, sin imágenes intraluminales sugerentes de trombos. Aorta de trayecto y calibre normales Cavidades cardíacas de características habituales. No observo linfonodos mediastinicos aumentados de tamaño. Tráquea y bronquios principales permeables. En ventana pulmonar, no presentan nódulos, focos de condensación, ni atelectasias. En cortes abdominales altos, se observa cálculo vesicular.

Impresión:
Exámen sin signos actuales de TEP hasta ramas lobares. Colelitiasis.